Hallazgos: Vía aérea principal permeable. No se observan focos de condensación ni derrame pleural. Pequeño nódulo de 4 mm en el segmento basal antero - medial del lóbulo inferior izquierdo (imagen 111). Grandes vasos mediastínicos de calibre conservado. Calcificaciones parietales de la aorta descendente. Corazón de tamaño normal. Linfonodos mediastínicos de tamaño normal. Esqueleto torácico sin lesiones destructivas. Pequeña hernia hiatal por deslizamiento. Fractura consolidada del cuarto arco costal derecho.
Impresión: Pequeño nódulo pulmonar izquierdo de naturaleza indeterminada. Hernia hiatal. Ateromatosis aórtica.